TC DE TÓRAX

HALLAZGOS:
Vía aérea principal permeable. No se observa imágenes de condensación ni nódulos sospechosos. Pequeños nódulos calcificados de 2 mm en los segmentos ápico-posterior del LSI (imagen 49) y basal anteromedial del LII (imagen 149), benignos. Pequeñas imágenes quísticas aéreas aisladas menores de 7 mm en lóbulo superior izquierdo y ambos lóbulos inferiores (imágenes 57, 126, 157, 188). Pueden corresponder a trazas de enfisema. No se identifica derrame pleural. Corazón de tamaño normal. Leve derrame pericárdico. Grandes vasos mediastínicos de calibre normal. No se visualizan linfonodos mediastínicos mayores de 10 mm. Esqueleto torácico sin lesiones traumáticas ni destructivas.

IMPRESIÓN:
Examen sin evidencia de diseminación torácica. Leve derrame pericárdico. Escasos quistes aéreos, posiblemente trazas de enfisema.